Tomografía computada de tórax
Hallazgos: Arteria pulmonar permeable y de calibre normal. Se observan mutiples defectos de llene en rama anterior del lóbulo superior derecho, así como también en las ramas anterior, medial, lateral y posterior basales derecha y en ramas antero medial, posterior y lateral basal izquierda. NO hay condensaciones pulmonares No hay derrame pleural Corazón de tamaño normal IMRPESION TOMOGRAFICA TEP con compromiso de ramas segmentarias bilaterales basales y del segmento anterior superior derecho.